Tomografía computada de tórax
Descripción de hallazgos: Atelectasia casi completa del lóbulo inferior derecho y parcial del lóbulo inferior izquierdo. Opacidades nodulares centrolobulillares de predominio en lóbulos superiores en menor número que en estudio previo. Leve engrosamiento septal liso de predominio en lóbulos superiores. Leve derrame pleural bilateral. Catéter venoso central derecho con extremo distal en vena cava superior. Marcapasos implantado región pectoral izquierda con cables continuos cuyos extremos distales se encuentran en orejuela derecha y ventrículo derecho. Órganos intraabdominales sin cambios significativos respecto a estudios previos. Alambres de esternotomía continuos. La distancia mínima entre el VD y la pared torácica es de 5 mm, medio a nivel de la apófisis xifoides.
Impresión diagnóstica: Aneurismas de aorta descendente, con signos de rotura inminente del ubicado proximal al tronco celíaco. Aneurisma de la aorta torácica con endoprótesis, sin variaciones respecto a exámenes previos. Prótesis de válvula aórtica. Algunos signos de edema pulmonar. Atelectasia de lóbulos inferiores. Leve derrame pleural bilateral. Ateromatosis aortocoronaria. Hipertrofia ventricular izquierda.